Antecedentes: Sepsis en estudio, Obs neumonía, parálisis cerebral, cifoescoliosis severa, falla renal aguda en resolución.
Hallazgos: Examen limitado por severa escoliosis y deformidad de la caja torácica. Vía aérea principal permeable. Foco de condensación y atelectasia que compromete casi la totalidad del lóbulo inferior izquierdo. Focos de relleno alveolar peribroncovasculares perihiliares bilaterales de predominio a izquierda asociados a algunos nodulillos centrolobulillares poco definidos. Pequeñas imágenes quísticas aéreas subpleurales en el pulmón izquierdo, inespecíficas. Leve derrame pleural izquierdo. Grandes vasos mediastínicos impresionan de calibre conservado. Corazón de tamaño normal. No se identifica adenopatías mediastínicas. No se observa fracturas.
Impresión diagnóstica: Hallazgos compatibles con neumonía bilateral.